TC DE TÓRAX

HALLAZGOS:
Árbol traqueo-bronquial principal permeable. Traqueocele de 9 mm en el aspecto posterior derecho del tercio medio. Como variante existen dos lóbulos derechos, superior e inferior. Bronquiectasias asociadas a cambios fibrosos pleuroparenquimatosos en el lóbulo superior derecho. Leve dilatación bronquial en la língula. Opacidades lineales irregulares subpleurales basales derechas y algunos nódulos calcificados, de aspecto residual. No se identifican focos de condensación. Opacidad nodular subpleural diafragmática izquierda. No se identifican nódulos sospechosos del parénquima pulmonar. Corazón de tamaño normal. No se identifica derrame pericárdico. Grandes vasos mediastínicos de trayecto no normal. Aumento de calibre de diámetro de la arteria pulmonar derecha, mide 29 mm en su origen. Linfonodos paratraqueal izquierdo y hiliar derecho prominentes. Incurvación escoliótica dorsal de convexidad izquierda en el decúbito. No se identifican lesiones óseas traumáticas ni destructivas. Colelitiasis. Quiste renal derecho.

IMPRESIÓN:
Cambios cicatriciales y pequeñas bronquiectasias superiores derechas.